Informe de TC de tórax

Descripción de hallazgos:
Signos de lobectomía inferior izquierda. Persisten nódulos de 3 mm en el segmento anterior del lóbulo superior derecho y en el lóbulo superior izquierdo (imagen 40). Nódulo calcificado de 3 mm en el lóbulo inferior derecho, benigno. No han aparecido nuevos nódulos. Superficies pleurales normales, sin derrame. Grandes vasos del mediastino de trayecto y calibre conservado. Corazón de tamaño normal. Mínimo derrame pericárdico, sin cambios. No se observan linfonodos mediastínicos aumentados de tamaño. No se identifican lesiones óseas. Tiroides heterogénea.

Impresión:
Cambios postquirúrgicos de lobectomía inferior izquierda. Pequeños nódulos pulmonares bilaterales de naturaleza indeterminada, sin cambios.